Informe de TC de tórax
Hallazgos: Tubo traqueal bien posicionado. Tráquea y bronquios principales permeables, el bronquio lobar inferior derecho presenta el lúmen completamente ocupado por contenido con densidad de líquido, y atelectasia lobar secundaria. Atelectasia pasiva parcial del lóbulo inferior izquierdo, atelectasia subsegmentaria del segmento superior de este lóbulo. No se observa derrame pleural. No se observa neumotórax. Aorta y arteria pulmonar de calibre normal, permeables. Corazón de tamaño normal. No observo alteraciones pericárdicas. No se demostró adenopatías mediastínicas. Sonda enteral por esófago torácico con extremo distal dirigido al abdomen. Sobre distensión del estómago, y leve dilatación del esófago torácico, sin observarse engrosamientos parietales.
Impresión diagnóstica: Atelectasia obstructiva del lóbulo inferior derecho que impresiona determinada por contenido mucoso endobronquial. Atelectasias pasivas subsegmentarias del lóbulo inferior izquierdo.